Informe de TC de tórax
Hallazgos: Tráquea y bronquios principales permeables, con algunas secreciones. Múltiples focos parcheados de vidrio esmerilado bilaterales, asociados a condensaciones y bandas parenquimatosas hacia la periferia, que comprometen todos los lóbulos, abarcando más del 70% del parénquima pulmonar. No se identifica derrame pleural ni pericárdico. Corazón de tamaño normal. El tronco arteria pulmonar permeable, así como sus ramas, mide 30 mm. Aorta permeable y de calibre normal. Catéter venoso central yugular izquierdo con extremo distal en vena cava superior, presenta un pequeño trombo adyacente al catéter a nivel de la inserción yugular. Estenosis de la confluencia yugulo- subclavia izquierda hasta 7 mm. Vena yugular interna derecha filiforme. Venas subclavias, braquiocefálicas y vena cava superior permeables, sin estenosis. No se identifica linfonodos aumentados de tamaño. No se observan lesiones óseas traumáticas ni infiltrativas.
Impresión: Extensa neumonía multifocal, con patrón altamente sugerente de Covid 19. Trombosis crónica de vena yugular interna derecha. Estenosis de la confluencia yugulo - subclavia izquierda y trombosis adyacente al catéter yugular izquierdo, no oclusiva.